Antecedentes clínicos de Ca de colon. Se dispone de tomografía computada previa del 10 de mayo del 2018 para comparar. Hallazgos Tráquea y bronquios de calibre normal, cava permeables. Escasas secreciones traqueales. Persiste leve enfisema pulmonar centrolobulillar de predominio en ambos lóbulos superiores. Bronquiectasias asociada a algunas áreas de fibrosis pulmonar bilateral de predominio en ambos lóbulos inferiores, língula y en menor media del lóbulo medio. Leve incremento de tamaño de nódulos pulmonares en segmento ápico posterior, en lóbulo medio y lóbulo inferior derecho, los que miden en 4, 5 y 6 mm en la actualidad siendo previamente de 3, 4 y 5 mm respectivamente. Probable nódulo en reborde posterior del segmento superior adyacente a áreas de retículo del parénquima pulmonar que no evidencia cambios significativos respecto del control previo. Se observa además pequeño nódulo en lóbulo inferior izquierdo de 3 mm no visible en estudio previo. Persiste leve diminución de volumen pulmonar en ambos lóbulos inferiores, sin cambios. No se han agregado áreas de condensación. Discretos focos en vidrio esmerilado pulmonares bilaterales, sin variaciones significativas. No hay evidencias de derrame pleural. Corazón de tamaño normal. Arteria pulmonar de calibre normal. Aorta de calibre normal, elongada, con placas de ateroma calcificadas en las paredes. Vena cava superior permeable. Elongación de troncos vasculares supraaórticos. Catéter venoso subclavio izquierdo con extremo distal en vena cava superior. No se han agregado adenopatías mediastínicas. Adenopatía en grupo paraesofágico izquierdo de 10 mm. Hernia hiatal. Engrosamiento parietal concéntrico esofágico distal que disminuye levemente el calibre y que mide hasta 6 mm de espesor. No se identifican lesiones óseas destructivas.

Impresión:
Control Ca de colon en tratamiento. Nódulos indeterminados pulmonares bilaterales que evidencian discreto incremento de tamaño no significativo respecto del control previo. Se sugiere controlar. Engrosamiento parietal del esófago distal y adenopatía periesofágica adyacente. Enfermedad pulmonar intersticial con algunos elementos de fibrosis. Enfisema pulmonar sin cambios.